TOMOGRAFÍA COMPUTADA DE TÓRAX
DESCRIPCIÓN DE HALLAZGOS: Se observa una gran masa mediastínica subcarinal con densidad de partes blandas, con centro hipodenso y pequeñas calcificaciones puntiformes en su espesor, de 70 x 33 x 52 mm, la que se extiende hacia el hilio derecho infiltrando el árbol bronquial derecho, con obstrucción completa del bronquio intermedio, determinando una atelectasia completa del lóbulo medio y lóbulo inferior ipsilateral. Hiperinsuflación compensatoria del lóbulo superior derecho. En el segmento superior del lóbulo inferior izquierdo se observa una masa pulmonar, de bordes bien definidos, lobulados, que contacta la pleura adyacente, que mide 44 x 16 x 32 mm, que no realza con la administración del medio de contraste y que presenta algunas imágenes aéreas en su interior. En el mismo segmento pulmonar en ubicación más craneal se observa otra lesión nodular, con densidad de vidrio esmerilado, de bordes irregulares, de 11 mm de diámetro. En ambos campos pulmonares se identifican además numerosos pequeños nódulos de hasta 5 mm. No se observa derrame pleural ni neumotórax. Grandes vasos mediastínicos de trayecto y calibre normales. Extensas calcificaciones en arco aórtico y aorta descendente. Defecto de llene de 6 mm en la vena pulmonar superior derecha compatible con trombo. Alteración difusa del esqueleto torácico con múltiples lesiones blásticas y algunas líticas en cuerpos vertebrales y esternón. Imágenes nodulares hepáticas hipodensas, la mayor de 23 mm en el segmento VIII.
IMPRESIÓN: Masa pulmonar del lóbulo inferior izquierdo de aspecto neoplásico, compatible con diagnóstico de referencia. Masa mediastínica subcarinal que impresiona corresponder a un conglomerado de adenopatías, con infiltración endobronquial y atelectasia combinada del lóbulo medio y lóbulo inferior derecho. Numerosos nódulos pulmonares bilaterales compatibles con implantes secundarios. Múltiples lesiones óseas de aspecto secundario. Trombo en vena pulmonar superior derecha. Imágenes nodulares hipodensas hepáticas que se sugiere estudiar en forma dirigida.